Informe de TC de tórax

Hallazgos:
Vía aérea principal permeable, con algunas secreciones traqueales. Pequeño traqueocele posterolateral derecho. No se observa focos de condensación. Leve derrame pleural derecho, con componente intracisural e imágenes densas en el aspecto posterior de la superficie pleural, posiblemente secundarias a pleurodesis. Tubo pleural con extremo subfrénico derecho. Bandas atelectásicas basales izquierdas. Aisladas burbujas de gas en el espacio pleural derecho. Pequeño nódulo pulmonar de 6 mm en el segmento superior del lóbulo inferior derecho (158), no comparable con pulmón atelectásico de examen previo. Grandes vasos mediastínicos permeables y de calibre normal. Pequeña calcificación en el origen de la arteria subclavia izquierda. Corazón de tamaño normal. Leve cantidad de líquido pericárdico. No se observaron adenopatías. Leve enfisema de partes blandas de la pared torácica lateral y posterior derecha. No se observan lesiones óseas de carácter agresivo.

Impresión diagnóstica:
Leve derrame pleural derecho drenado. Pequeño nódulo pulmonar del lóbulo inferior derecho de naturaleza indeterminada.